Tomografía computada de tórax

Hallazgos:
Signos de exéresis del tercio medio e inferior del esternón, con conservación del manubrio y parte del tercio superior de éste. El lecho operatorio muestra una colección con densidad líquida y escasas burbujas de gas en su interior, la cual mide aproximadamente 8 x 1.4 cm en torno a ella hay un extenso engrosamiento con densidad de partes blandas, con discreto realce tras la inyección de contraste y que ocupa también el tejido celular subcutáneo del área operatoria, puede corresponder a tejido cicatricial o a recidiva local de su enfermedad de base. No observo adenopatías mediastínicas. Grandes vasos mediastínicos de calibre y configuración habitual. Corazón de tamaño normal. No observo nódulos pulmonares. Banda atelectásica en la base derecha. Calcificaciones en arterias coronarias.

Impresión:
Control de Tu esternal operado, colección con contenido líquido y gas en el sitio operatorio. Importante aumento de volumen de partes blandas en torno a esta colección descrita, que podría corresponder a remanente lesional - recidiva o menos probable a proceso cicatricial.